Hallazgos:
Tráquea y bronquios permeables. No se observan focos de condensación o nódulos mayores de 5 mm. Leve irregularidad subpleural en la regiones superiores inespecífica. No se observan nódulos o micronódulos con distribución perilinfática en el espesor del parénquima. Cisura de morfología conservada, sin imágenes nodulares asociadas. Mínimo aumento de atenuación en vidrio esmerilado y retículo subpleural derecho. Superficies pleurales normales. Aorta torácica y arteria pulmonar de calibre conservado. Escasas placas de ateroma cálcicas en la pared aórtica y marginal con. Corazón de tamaño normal. Estructura ósea sin lesiones destructivas o infiltrativas.

Impresión diagnóstica:
Leve irregularidad subpleural superior bilateral inespecífica que puede ser residual o estar en contexto de una silicosis.